TC de tórax
Descripción de hallazgos: Árbol traqueo-bronquial principal permeable. Pequeño traqueocele en relación a la pared posterior de la tráquea proximal. Pulmones adecuadamente insuflados, sin imágenes de condensación. Mínimo enfisema centrolobulillar. Pequeño nódulo sólido de 3 mm en el segmento apicoposterior (imagen 55). Nódulo sólido de 5 mm en el segmento basal lateral del LII (imagen 109). Superficies pleurales y pericardio sin alteraciones. Corazón de tamaño normal. Grandes vasos mediastínicos de trayecto y calibre normales. No se observan linfonodos mediastínicos aumentados de tamaño. Esqueleto torácico sin lesiones. Colelitiasis.
Impresión: Nódulos pulmonares izquierdos de aspecto indeterminado. Mínimo enfisema centrolobulillar.